TOMOGRAFÍA COMPUTADA DE TÓRAX

HALLAZGOS:
Examen técnicamente adecuado, con buena opacificación de la arteria pulmonar y sus ramas. No se observan defectos de llene en el árbol arterial pulmonar compatibles con trombos. Tronco de la arteria pulmonar de 30 mm de diámetro. Cámaras cardiacas de tamaño conservado, con relación VD/VI < 1. Grandes vasos mediastínicos sin alteraciones. No se observan linfonodos mediastínicos aumentados de tamaño. Superficies pleurales y pericardio sin alteraciones. Árbol traqueo-bronquial principal permeable. Pulmones sin imágenes de condensación. Nódulos pulmonares en los segmentos anterior del lóbulo superior derecho, lateral del lóbulo medio y segmento basal posterior del lóbulo inferior derecho. Compromiso pulmonar difuso caracterizado por tractos fibrosos periféricos, bronquiectasias por tracción, leve disminución de volumen pulmonar. No se observa panalización categórica. Esqueleto torácico con cambios degenerativos.

IMPRESIÓN:
Examen sin evidencias de tromboembolismo pulmonar. Enfermedad pulmonar difusa, sin mayores cambios respecto al examen previo. Nódulos pulmonares de aspecto inespecífico.